HALLAZGOS: Examen limitado por artefacto de movimiento. Bajo estas condiciones: Árbol tráqueo-bronquial principal permeable. Disminución de volumen y focos de condensación y atelectasia hacia ambas bases pulmonares. Bandas atelectásicas subsegmentarias en lóbulo medio y língula. No se observa engrosamiento septal, del intersticio axial ni patrón nodular. Tampoco se observan imágenes reticulares, vidrio esmerilado ni bronquiectasias. Elevación de ambos hemidiafragmas, mayor a derecha. Derrame pleural en ambas bases pulmonares. No se observa linfonodos mediastínicos aumentados de tamaño. Corazón de tamaño normal. Grandes vasos mediastínicos de trayecto y calibre normal.
IMPRESIÓN: Gruesas atelectasias en ambas bases pulmonares. Derrame pleural bilateral. Elevación diafragmatica.